HALLAZGOS:
A derecha se identifica fracturas de arcos costales 6 y 7 en su aspecto lateral, identificándose a este nivel moderado derrame pleural con algunos lóculos más densos que produce condensaciones de aspecto atelectásico. Con disminución de volumen del pulmón derecho. El pulmón izquierdo no presenta alteraciones evidentes. A izquierda no se observa derrame pleural ni lesiones óseas. Corazón de tamaño normal límite. Algunas adenopatías paratraqueal anterior de 2 cm.

IMPRESIÓN DIAGNÓSTICA:
Derrame pleural a derecha con componente denso que puede estar en el contexto de hemotórax en resolución, secundaria a las fracturas costales descritas. Disminución de volumen y atelectasias en campo pulmonar derecho.